TC DE TÓRAX
DESCRIPCIÓN DE HALLAZGOS: Edema glótico, que determina obstrucción completa. Engrosamiento parietal circunferencial del esófago en todo su trayecto, de aspecto edematoso. No se identifica neumomediastino. Grandes vasos mediastínicos de trayecto y calibre normales. Ateromatosis cálcica aórtica y de troncos supraórticos. No se observan linfonodos mediastínicos aumentados de tamaño. Árbol traqueo-bronquial principal permeable. Pulmones adecuadamente insuflados, sin imágenes de condensación ni nódulos mayores a 3 mm. Superficies pleurales y pericardio sin alteraciones. Corazón de tamaño normal. Esqueleto torácico sin lesiones traumáticas ni infiltrativas evidentes. Cambios degenerativos de columna dorso lumbar.
IMPRESIÓN: Engrosamiento parietal del esófago y de la glotis, de aspecto edematoso, sin signos de neumomediastino. Ateromatosis calcica aortica